Informe de TC de tórax

Hallazgos:
Tráquea y bronquios principales permeables, de calibre conservado. Corazón de tamaño normal. No se identifica derrame pericárdico. No se observan adenopatías mediastínicas. Aorta y ramas supra aórticas principales permeables, de calibre normal. Las arterias pulmonares de calibre normal, mide 22 mm de diámetro. Extenso derrame pleural derecho, que impresiona coleccionado, sin captación de sus paredes. Se observa atelectasias completa del lóbulo inferior y medio derechos. En relación al arco posterior de la séptima costilla izquierda, y en concordancia con nódulo visto en radiografía se identifica un foco de esclerosis ósea prominente compatible con callo óseo. No se identifica neumotórax. En los cortes altos del abdomen se identifica severa disminución de tamaño del parénquima hepático, el que presenta contornos nodulares. Aumento de tamaño del bazo. Abundante circulación colateral. Leve ascitis.

Impresión diagnóstica:
Derrame pleural derecho que impresiona coleccionado probablemente secundario a pleurodesis. Atelectasia completa del lóbulo medio e inferior derechos. Fractura costal izquierda consolidada. Signos de daño hepático crónico asociado a hipertensión portal.